Tomografía computada de tórax

Hallazgos:
Examen técnicamente adecuado, con buena opacificación de la arteria pulmonar y sus ramas. No se observan defectos de llene en el árbol arterial pulmonar compatibles con trombos. Tronco de la arteria pulmonar de 28 mm de diámetro. Cardiomegalia a expensas del ventrículo izquierdo, con relación VD/VI < 1. Pericardio sin alteraciones. Grandes vasos mediastínicos sin alteraciones. Algunos linfonodos mediastínicos aumentados de tamaño, el mayor a nivel paratraqueal derecho mide 14 mm en su eje corto. Derrame pleural laminar bilateral Árbol traqueo-bronquial principal permeable. Tubo endotraqueal a 28 mm de la carina. Atelectasia de ambos lóbulos inferiores, parcial a derecha y total a izquierda. No se identifican otras imágenes de condensación ni nódulos mayores de 6 mm. Engrosamiento del intersticio periférico y leve engrosamiento del intersticio axial, compatible con edema. Se asocia a discretos focos de vidrio esmerilado parchados mayormente distribuidos hacia las bases. Esqueleto torácico sin lesiones.

Impresión:
Examen sin evidencias de tromboembolismo pulmonar. Signos de edema pulmonar, asociado a cardiomegalia y derrame pleural laminar bilateral. Atelectasias de ambos lóbulos inferiores, de mayor magnitud a izquierda Algunos linfonodos mediastínicos aumentados de tamaño de naturaleza inespecífica.